Informe de TC de tórax

Hallazgos:
Árbol traqueo-bronquial principal permeable. No se observan condensaciones pulmonares. Nódulo de 3 mm en el segmento superior del lóbulo inferior derecho (156), y otro poligonal pericisural derecho (146) y en el segmento anteromedial del lóbulo inferior izquierdo de 3 mm, sin variaciones respecto a estudio previo. Superficies pleurales y pericardio sin alteraciones. Corazón de tamaño normal. Grandes vasos mediastínicos de calibre y trayecto conservado. No se observan adenopatías mediastínicas. Esqueleto torácico sin lesiones infiltrativas ni traumáticas evidentes.

Impresión:
Pequeños nódulos pulmonares, sin cambios respecto a estudio previo.